TC de tórax
Antecedentes: Linfoma no Hodgkin del manto. Etapificación post segundo ciclo. Se compara con tomografía del 27 de marzo de 2018.
Hallazgos: Tráquea y bronquios permeables. Persiste un moderado derrame pleural derecho con atelectasia casi completa del lóbulo inferior. No se han agregado focos de condensación o nódulos. No se observa derrame pleural en el lado izquierdo. Han disminuido de tamaño las adenopatías cervicales inferiores, axilares, supraclaviculares y mediastínicas descritas previamente. Medían hasta 15 mm en el examen previo y actualmente no mide más de 12 mm. Corazón y grandes vasos sin variaciones. No se observan signos de tromboembolismo pulmonar. Estructura ósea sin lesiones destructivas o infiltrativas.
Impresión diagnóstica: Disminución de tamaño de las adenopatías de la pared torácica y mediastínicas descritas previamente. Derrame pleural derecho y atelectasia del lóbulo inferior sin cambios.